Informe de TC de tórax
Hallazgos: Examen técnicamente adecuado, con buena opacificación de la arteria pulmonar y sus ramas. No se observan defectos de llene en el árbol arterial pulmonar compatibles con trombos. Tronco de la arteria pulmonar de 26 mm de diámetro. Relación VD/VI < 1. Ambos valores en rango normal. Grandes vasos mediastínicos sin alteraciones. Cateter de quimioterapia con su extremo distal en tronco venos braquiocefalico izquierdo. Adenopatia paraesofágica de 12 mm. Corazón de tamaño normal. Derrame pericardico laminar. Superficies pleurales y pericardio sin alteraciones. Árbol traqueo-bronquial principal permeable. Múltiples nódulos y masas sólidas pulmonares bilaterales multisegmentarias.
Impresión: Examen sin evidencias de tromboembolismo pulmonar. Masas y nódulos pulmonares bilaterales compatibles con implantes secundarios de primario conocido.